TC de tórax

Descripción de hallazgos:
Traquea y bronquios permeables, de calibre conservado. Parénquima pulmonar de estructura normal, sin focos de condensación ni nódulos mayores de 3 mm. Tenue aumento de densidad en vidrio esmerilado en el parénquima asociado a un patrón reticular de predominio basal que puede corresponder a una enfermedad pulmonar intersticial inicial. No se observa derrame pleural. Corazón de tamaño normal . Gruesas calcificaciones en la válvula mitral. Calcificaciones parietales en la raíz aórtica, cayado aórtico y de aorta descendente. Dilatación de aorta ascendente en su porción tubular con un diámetro máximo de 44 mm. El cayado aórtico y la aorta descendente son de calibre normales. Linfonodos hiliares y mediastínicos menores de 10 mm.

Impresión:
Tenue patrón reticular y opacidades en vidrio esmerilado en el parénquima pulmonar que pueden corresponder a una enfermedad pulmonar intersticial inicial. Valvulopatía aórtica. Dilatación de aorta ascendente. Arterioesclerosis aórtica y de arterias coronarias.